Hallazgos:
Aorta de calibre normal en segmeto toráxico y abdominal con extensa ateromatosis calcica y trombo mural en segemto toráxico.. No se observa imagen de disección y existe una adecuada permeabilidad de sus ramas principales, incluyendo, tronco celiaco, mesenterica superior e inferior y arterias renales. Adenopatias mediastínicas de hasta 10 mm pretraqueales. Hernia hiatal con ascenso gastrico. Derrame pleural leve bilateral Quiste simple renal izquierdo de 33mm